TC DE TÓRAX

DESCRIPCIÓN DE HALLAZGOS:
Ascenso del hemidiafragma derecho. Vía aérea central permeable. Escasas secreciones en tráquea . No se observa imágenes de condensación. Atelectasia parcial del lóbulo medio y de los segmentos basales anterior y lateral del lóbulo inferior derecho. Retículo intralobulillar, vidrio esmerilado y engrosamiento septal en el aspecto posterior de ambas bases pulmonares asociado a aisladas bronquielectasias por tracción. Leve enfisema centrolobulillar y paraseptal. Imagen quística de 25 mm en el segmento basal posterior-lateral del lóbulo inferior derecho. No se observa nódulos sospechosos. Superficies pleurales y pericardio sin alteraciones. Corazón aumentado de tamaño a expensas de ambas aurículas. Prótesis valvulares mitral y tricuspídea. Calcificaciones coronarias. Grandes vasos mediastínicos de calibre y trayecto normales, permeables. Escasas placas ateromatosas cálcicas aórticas y de vasos supraaórticos. No se observa linfonodos mediastínicos aumentados de tamaño. Tiroides con dos nódulos hipodensos bilaterales de hasta 8 mm. Esqueleto torácico sin lesiones infiltrativas evidentes. Alambres de esternotomía contínuos.

IMPRESIÓN:
Leve enfisema pulmonar asociado a fenómenos fibróticos pulmonares iniciales. Cardiomegalia. Nódulos tiroídeos. Ateromatosis aortocoronaria y de vasos supraaórticos.